TC DE TÓRAX
HALLAZGOS: Tráquea y bronquios principales permeables. Resolución casi completa de los focos de vidrio esmerilado y consolidación bilaterales, persistiendo sólo tenues focos de vidrio esmerilado en lóbulo medio y lóbulo inferior derecho. No han aparecido nuevos focos de condensación ni nódulos sospechosos. Superficies pleurales sin alteraciones. Corazón de tamaño normal. Pericardio fino. Grandes vasos mediastínicos de trayecto y calibre normal. No se observan linfonodos aumentados de tamaño. Esqueleto tóracico sin lesiones traumáticas ni destructivas. Costilla cervical bilateral, como variante anatómica.
IMPRESIÓN: Resolución casi total de la neumonía multifocal.